Informe de TC de tórax

Hallazgos:
Vía aérea central permeable. No se observa imágenes de condensación. Nódulos pulmonares izquierdos calcificados, benignos. No se observa derrame pleural ni neumotórax. Grandes vasos mediastínicos de trayecto y calibre conservados. No se observa linfonodos mediastínicos aumentados de tamaño. Cámaras cardiacas de tamaño normal. Hernia hiatal por deslizamiento, con parte del fondo gástrico en el tórax. Nódulo tiroideo derecho hipodenso de aproximadamente 10 mm.

Impresión diagnóstica:
Examen sin evidencias de diseminación macroscópica intratorácica de enfermedad de base. Hernia hiatal por deslizamiento.